Informe de TC de tórax
Hallazgos: Se logra adecuado contraste a nivel de arteria pulmonar y sus ramas segmentarias. No se identifican defectos de llene endoluminales compatibles con trombos. Arteria pulmonar de calibre normal, mide hasta 27 mm de diámetro maximo. La relación ventrículo derecho - ventrículo izquierdo es menor a 1 y no se observa desviación del tabique interventricular hacia la izquierda. Aorta torácica y troncos arteriales supra aorticos de calibre normales y permeables. Corazón aumentado de tamaño, sin derrame pericardico. Árbol tráqueo-bronquial principal de calibre normal y permeable. Pulmones bien insuflados, sin focos de condensación. Se observa engrosamiento del interesticio peribronquial axial, asociadas a algunas áreas de mayor densidad en vidrio esmerilado. No hay derrame pleural ni neumotórax. No se observa linfonodos mediastínicos mayores a 10 mm. Litiasis de 5 mm en el riñon derecho.
Impresión: Examen negativo para tromboembolismo pulmonar. Engrosamiento del intersticio peribronquial axial, asociado a algunas áreas con mayor densidad en vidrio esmerilado, compatible con congestión pulmonar. Cardiomegalia.